Tomografía computada de tórax

Antecedentes: EPOC. Se cuenta con tomografía de 2011. Hemos. Vía aérea principal permeable. No se observa focos de condensación. Moderado enfisema pulmonar, de predominio paraseptal, de mayor cuantía. Han aparecido algunas opacidades reticulares y en vidrio esmerilado periféricas en el lóbulo inferior izquierdo en relación a áreas de enfisema. Opacidad nodular alargada de 7 mm en el segmento apicoposterior de lóbulo superior izquierdo. Pequeño nódulo sólido de 3 mm en el segmento lateral del lóbulo medio, sin cambios (imagen 163). Nódulos calcificados bilaterales, benignos. No se observa derrame pleural. Pequeñas hernias diafragmáticas posteriores, con contenido adiposo. Grandes vasos mediastínicos de calibre conservado. Placas de ateroma calcificadas parietales aórticas. Corazón de tamaño normal. No se observa derrame pericárdico. Calcificaciones coronarias. No se observa linfonodos mediastínicos medio de 10 mm. Secuelas de fractura del sexto arco costal derecho. Hemangioma del cuerpo vertebral T10.

Impresión diagnóstica:
Enfisema pulmonar moderado, mayor que en examen previo y aparición de signos de enfermedad pulmonar intersticial relacionada al tabaco. Ateromatosis aortocoronaria. Opacidad nodular focal del lóbulo inferior izquierdo, de naturaleza indeterminada.